Tomografía computada de tórax

Hallazgos:
Árbol tráqueo-bronquial principal permeable. Escaso contenido traqueal que se modifica con la tos. Enfisema centrolobulillar y paraseptal predominantemente en lóbulos superiores, con bulas en ambos pulmones, la mayor de 8 cm en el segmento anterior del LSI. Nódulo sólido de 5 mm en segmento anterior del LSD, adyacente a cisura menor. Opacidad nodular de 4 mm. en segmento lingular superior. Sin variación respecto a examen previo. Grandes vasos mediastínicos de trayecto y calibre normal. Calcificaciones parietales aorticas y de ramas principales y de arterias coronarias. No se observa derrame pleural. No se observa linfonodos mediastínicos aumentados de tamaño. Corazón de tamaño normal.

Impresión:
Enfisema pulmonar. Nódulos pulmonares de naturaleza indeterminada, estables.